Informe de TC de tórax

Descripción de hallazgos:
Árbol tráqueo-bronquial principal permeable. Focos de condensación en lóbulo superior derecho y en segmentos superior y basal medial de lóbulo inferior derecho. Se asocia a áreas parcheadas con atenuación en vidrio esmerilado y áreas de menor atenuación determinando un patrón en mosaico. Pulmón izquierdo marcadamente disminuido de volumen con desviación del mediastino a izquierda y ascenso de hemidiafragma ipsilateral. Se observan múltiples imágenes quísticas y bronquiectasias. Algunos nódulos calcificados bilaterales. Derrame pleural laminar a izquierda. Aorta torácica elongada, de calibre normal. Ateromatosis aórtica, de troncos supraaórticos y arterias coronarias. Tronco de la arteria pulmonar de calibre aumentado. Mide hasta 40 mm No se observa linfonodos mediastínicos aumentados de tamaño. Corazón de tamaño normal. Cambios degenerativos en columna dorsal. Incidentalmente colelitiasis.

Impresión:
Los hallazgos descritos en parénquima pulmonar derecho son compatibles con neumonia multifocal. Cambios de aspecto secuelar en pulmón izquerdo, sin cambios respecto a TC de 2010. Tronco de la arteria pulmonar de calibre aumentado, lo que puede estar en el contexto de hipertensión pulmonar. Ateromatosis aórtica, de troncos supraaórticos y arterias coronarias. Colelitiasis.